Informe de TC de tórax

Hallazgos:
Arbol tráqueo bronquial principal permeable. Aorta ascendente dilatada desde su origen, alcanza un diámetro máximo de 4.8 cm. en su tercio medio. Tronco de la arteria pulmonar dilatado hasta 3.2 cm. Corazón aumentado de tamaño, gruesas calcificaciones en anillo valvular mitral. Atelectasia pasiva del lóbulo inferior derecho y medio, secundario a derrame pleural derecho moderado a severo, con fino realce de hojas pleurales. Calcificaciones perifericas en parenquima pulmonar en LID. Se observan algunas bulas no mayores a 8 mm. fundamentalmente en el lóbulo inferior izquierdo. No se observa derrame pleural a izquierda. Múltiples calcificaciones de arco aórtico y aorta descendente. No observo linfonodos mediastínicos mayores a 10 mm.

Impresión diagnóstica:
Derrame pleural derecho moderado a severo. Dilatación aneurismática de aorta ascendente. Cardiomegalia. Enfermedad ateromatosa aórtica.